Hallazgos:
Árbol traqueo-bronquial principal permeable. Tubo traqueo bronquia con extremo distall a 20 mm de la carina. Múltiples focos de condensación en ambos pulmones. Masas de 38 y 40 mm en el lóbulo superior derecho. Enfisema septal bilateral. Derrame pleural derecho de moderada-severa cuantía, asociado a atelectasia pasiva del lóbulo inferior derecho. Corazón de tamaño normal. Grandes vasos mediastínicos de trayecto y calibre normales. Linfonodos paratraqueales, de la ventana pulmonar, prevasculares, subcarinales, paracardiacos y paraaórticos. Esqueleto torácico sin lesiones. Aorta con placas de ateroma, algunas calcificadas.

Impresión:
Masas pulmonares derechas condensantes y focos de condensación bilaterales, asociados a adenopatías mediastínicas, pudiera ser de origen neoplásico, sin poderse descartar una patología infecciosa asociada. Derrame pleural de moderada a severa cuantía a derecha, con atelectasia pasiva del lóbulo inferior derecho.